Informe de TC de tórax

Hallazgos:
Tráquea y bronquios permeables y de calibre normal. Arquitectura pulmonar conservada. No se observa imágenes de condensación. Persiste nódulo sólido de 3 mm en segmento posterior del LSD (IM 50). Se observan también otros pequeños nódulos bilaterales, de hasta de 3 mm, todos sin variaciones. También se encuentra sin cambios el nódulo poligonal paracisural derecho de 4 mm, con aspecto de linfonodo intrapulmonar. Superficies pleurales y pericardio sin alteraciones. No se observa derrame pleural. Grandes vasos mediastínicos y supraaórticos de calibre y trayecto normal. Corazón de tamaño normal. Calcificaciones coronarias. No se observa linfonodos mediastínicos aumentados de tamaño ni masas mediastínicas. Esqueleto torácico sin lesiones destructivas.

Impresión:
Pequeños nódulos pulmonares bilaterales de naturaleza indeterminada, sin cambios. Ateromatosis cálcica coronaria.